DESCRIPCIÓN DE HALLAZGOS:
Tubo endotraqueal cercano a la carina. Catéter de arteria pulmonar avanzado hasta rama intrapulmonar del lóbulo medio. Línea venosa en vena cava superior. Focos de condensación en ambos lóbulos inferiores, los lóbulos superiores y el lóbulo medio se observan expandidos. Aumento de tamaño global de las cámaras cardíacas. Clips metálicos por cirugía de re-vascularización miocárdica.